Tomografía computada de tórax

Hallazgos:
Árbol traqueo bronquial principal permeable. Múltiples nódulos pulmonares bilaterales de distribución al azar, rodeados por un halo en vidrio esmerilado, de hasta 12 mm a derecha. Atelectasia subsegmentaria de segmentos basales posteriores de los lóbulos inferiores. Superficies pleurales sin alteraciones. Corazón de tamaño normal. Pericardio sin alteraciones. Grandes vasos mediastínicos de trayecto y calibre conservados. Placa de ateroma calcificadas en el origen de la arteria subclavia izquierda. No se identifican linfonodos mediastínicos aumentados de tamaño. Cambios degenerativos en la columna dorsal. No se observa lesiones óseas destructivas.

Impresión:
Nódulos pulmonares bilaterales compatibles con implantes secundarios.